Tomografía computada de tórax

Antecedentes:
Cáncer de mama izquierda. Seguimiento.

Descripción de hallazgos:
Árbol traqueo-bronquial principal permeable. Leves cambios actínicos periféricos en el lóbulo superior izquierdo. Lesión nodular de 10 mm en la región mamaria izquierda, sin cambios. Ya no se visualizan tres nódulos de la región mamaria izquierda y uno de la derecha, observados en estudio previo. Nódulos pulmonares bilaterales, de similar tamaño respecto examen anterior (imágenes 195,122, 148, 163). No se observan imágenes de condensación. No se identifica derrame pleural ni pericárdico. Corazón de tamaño normal. Grandes vasos mediastínicos de trayecto calibre conservados. Leve ateromatosis aórtica. Esqueleto torácico sin lesiones traumáticas ni destructivas. Nódulo tiroideo hipodenso derecho parcialmente visible.

Impresión:
Regresión de lesiones nodulares mamarias visibles previamente. Nódulos pulmonares conocidos, sin cambios Ateromatosis aórtica. Nódulo tiroideo derecho.